Tomografía computada de tórax
Descripción de hallazgos: Arbol traqueo-bronqueal permeable. Pulmones insuflados, sin imágenes de condensación ni nódulos mayores a 3 mm Superficies pleurales y pericardio sin alteraciones. Corazón de tamaño normal. Grandes vasos mediastínicos de trayecto y calibre normales. El tronco de la arteria pulmonar mide 20 mm y la aorta ascendente mide 24 mm. No se observan linfonodos mediastínicos aumentados de tamaño. Esqueleto torácico sin lesiones destructivas. Nódulo de mama derecha en el cuadrante superointerno de 24 mm que debe corresponder a la lesión neoplásica. Linfonodos axilares levemente aumentados de tamaño.
Impresión diagnóstica: Examen sin hallazgos sugerentes de diseminación. Nódulo de mama derecha.